TC de tórax
Descripción de hallazgos: Se obtuvo buena representación del territorio arterial pulmonar tras la inyección de medio de contraste. El tronco de la arteria pulmonar es de calibre normal. Se observa material hipodenso ocupando parcialmente el lumen a nivel distal de la arteria pulmonar izquierda, con extensión hacia la rama interlobar y algunas segmentarias lingulares y del lóbulo inferior. A derecha se observa similares hallazgos en ramas segmentarias para el lóbulo medio, basales posterior y medial. La relación de diámetro entre ventrículo derecho e izquierdo es menor a 1. En el parénquima pulmonar se observa focos de relleno alveolar hipodensos, uno a nivel de segmento lingular inferior y un segundo segmento basal anterior del lóbulo inferior izquierdo, hay otros focos de menor tamaño en los segmentos basal posterior del lóbulo inferior izquierdo y basal lateral del lóbulo inferior derecho. No hay derrame pleural. No observo alteraciones pericárdicas. Aorta torácica de calibre y trayecto normal. Como variante anatómica se ve una costilla supernumeraria intratoracica superior derecha.
Impresión: Trombo-embolismo pulmonar que compromete rama principal distal a izquierda y ramas segmentarias a derecha. Múltiples infartos pulmonares, mayor a nivel basal izquierdo.